TC de tórax

Antecedentes clínicos:
Neoplasia renal en control. Metástasis pulmonares. Se cuenta con tomografías previas, la última de 22 de febrero.

Descripción de hallazgos:
Los nódulos pulmonares no presentan cambios excepto el nódulo ubicado en la língula que medía 5 mm y actualmente mide 6 mm. No han aparecido otros nódulos ni focos de condensación. Cambios cicatriciales en la base hemitórax izquierdo sin variaciones. Aorta torácica y arteria pulmonar de calibre normal. Aterosclerosis aórtica y coronaria. Corazón de tamaño normal. Ha aumentado de tamaño con ganglio hiliar derecho que medía 4 mm y actualmente mide 8 mm. No se observan lesiones óseas.

Impresión:
Discreto aumento de tamaño del nódulo de la língula. Adenopatía hiliar derecha.